INFORME DE TC DE TÓRAX
HALLAZGOS: Vía aérea principal permeable. No se observa imágenes de condensación. Nódulo sólido de 5 mm en el segmento superior del lóbulo inferior derecho (imagen 165). Pequeños nódulos periféricos calcificados de los lóbulos inferiores, mayores a izquierda, algunos de ellos ramificados, sin significado patológico específico. Enfisema centrolobulillar en trazas. Superficies pleurales y pericardio sin alteraciones. Grandes vasos mediastínicos de calibre conservado. Ateromatosis aórtica y coronaria. Corazón de tamaño normal. No se observan linfonodos mediastínicos aumentados de tamaño. Disminución de la mineralización ósea de los cuerpos vertebrales en forma difusa. Leve retrolistesis de L2.
IMPRESIÓN DIAGNÓSTICA: Nódulo sólido del lóbulo inferior derecho de naturaleza indeterminada. Ateromatosis aórtica y coronaria.